INFORME DE TC DE TÓRAX

HALLAZGOS:
Vía aérea principal permeable. No se observa focos de condensación. Engrosamiento septal liso pulmonar bilateral asociado algunos focos de vidrio esmerilado peribroncovasculares en los lóbulos superiores. También hay vidrio esmerilado periférico en gran parte del lóbulo inferior derecho, pudiera corresponder a edema ex vacuo. Engrosamientos pleuroparenquimatosos apicales bilaterales. Derrame pleural derecho leve y moderado izquierdo, con densidad de agua y sin signos de organización. Drenaje multipropósito en el receso posteromedial del espacio pleural derecho. Tiroides algo aumentada de tamaño, con calcificaciones a derecha. Grandes vasos mediastínicos con leve dilatación de arteria pulmonar, que mide 31 mm. Calcificaciones parietales aórticas. Catéter central periférico izquierdo con extremo distal en la unión cavo atrial. Corazón de tamaño normal. Calcificaciones coronarias. No se observa derrame pericárdico. Sonda enteral avanzada a estómago. No se observa adenopatías según criterio de tamaño. Fracturas con signos de consolidación en evolución costales bilaterales.

IMPRESIÓN DIAGNÓSTICA:
Hallazgos compatibles con edema pulmonar. Derrame pleural bilateral mayor a izquierda. Ateromatosis aortocoronaria. Leve dilatación de la arteria pulmonar. Fracturas costales bilaterales.